Tomografía computada de tórax
Antecedentes: Neumonitis por hipersensibilidad, recidiva. Se compara con examen de enero de 2017.
Descripción de hallazgos: Vía aérea principal permeable. No se observa focos de condensación. Persiste el compromiso pulmonar bilateral caracterizado por mosaico, vidrio esmerilado parcheado predominantemente peribroncovascular, asociado a engrosamiento septal perilobulillar, algunos quistes pulmonares y micronódulos centrolobulillares, sin panalización sin cambios significativos respecto a examen previo. Algunas bronquiectasias y bronquiolectasias bilaterales, en relación a las alteraciones parenquimatosas. No se observa derrame pleural. Superficie pleural lisa. Grandes vasos mediastínicos permeables y de calibre conservado. Corazón de tamaño normal. No se observa adenopatías mediastínicas. Esqueleto sin lesiones destructivas.
Impresión: Enfermedad pulmonar difusa compatible con diagnóstico de referencia, estable.